Tomografía computada de tórax

Descripción de hallazgos:
Examen técnicamente adecuado, con buena opacificación de la arteria pulmonar y sus ramas. No se observan defectos de llene en el árbol arterial pulmonar, a nivel de ramas principales y segmentarias, compatibles con trombos. Tronco de la arteria pulmonar de 28 mm de diámetro. Cámaras cardiacas de tamaño conservado, con relación VD/VI < 1. Grandes vasos mediastínicos sin alteraciones. No se observan linfonodos mediastínicos aumentados de tamaño. Linfonodos hiliares bilaterales de hasta 10 mm. Leve derrame pleural bilateral. Árbol traqueo-bronquial principal permeable. Tenues opacidades en vidrio esmerilado peribroncovasculares bilaterales, mayores en el lóbulo superior derecho. Opacidades de relleno alveolar bibasales. Atelectasias subsegmentarias en los lóbulos inferiores. Nódulo poligonale de 6 mm en segmento anterior del lóbulo superior izquierdo. Nódulo de 6 mm en el segmento lateral del lóbulo medio. Catéter venoso con su extremo distal en aurícula derecha.

Impresión:
Examen sin evidencias de tromboembolismo pulmonar. Opacidades de relleno alveolar bibasales y opacidades en vidrio esmerilado bilaterales, de naturaleza indeterminada. Dentro de los posibles diagnósticos diferenciales se debe considerar una posible causa inflamatoria. Derrame pleural bilateral de leve cuantía. Nódulo pulmonar sólido del lóbulo medio de naturaleza indeterminada.